Hallazgos:
Focos de condensación parchados bilaterales periféricos de distribución predominante en lóbulos superiores, algunos marginados por vidrio esmerilado subpleural, sin imágenes de cavitación. Algunos septos interlobulillares engrosados. Escasas imágenes de enfisema paraseptal en lóbulos superiores. Superficie pleural y pericardio sin lesiones. Corazón de tamaño normal. Grandes vasos mediastínicos de trayecto y calibre normal. Como variante anatómica la arteria carótida común izquierda nace de tronco braquiocefálico. Placas hipodensas en aorta descendente. Adenopatías mediastínicas paratraqueales derechas, subcarinales e hiliares bilaterales de hasta 13 mm. No se observan lesiones infiltrativas en esqueleto torácico. Colelitiasis.

Impresión:
Condensación multifocal con características altamente sugerentes de neumonia eosinófila crónica. No es posible descartar coexistencia de focos de neumonia organizada. Adenopatías hiliares y mediastínicas.